Hallazgos: Árbol traqueo-bronquial principal permeable. Pequeñas irregularidades en la tráquea superior, sin cambios desde el 2016. Nódulos pulmonares bilaterales menores de 5 mm, sin cambios significativa de tamaño respecto a controles previos. No han aparecido nuevos nódulos. No se identifican focos de condensación. Mínimo engrosamiento septal liso en los lóbulos superiores, inespecífico. No se observa derrame pleural ni pericárdico. Corazón de tamaño normal. Grandes vasos mediastínicos de trayecto y calibre conservados. No se identifica adenopatías mediastínicas ni hiliares. Algunas calcificaciones en linfonodos paratraqueales e hiliares izquierdos. No han aparecido lesiones agresivas en el esqueleto torácico. Nódulo tiroideo izquierdo sin cambios.
Impresión diagnóstica: Control de nódulos pulmonares bilaterales, sin cambios respecto a estudios previos. Resto estudio sin nuevos hallazgos relevantes que consignar.